TC de tórax
Hallazgos: Examen técnicamente adecuado, con buena opacificación de la arteria pulmonar y sus ramas. No se observan defectos de llene en el árbol arterial pulmonar compatibles con trombos. Tronco de la arteria pulmonar de 29 mm de diámetro. Cardiomegalia, con relación VD/VI < 1. Grandes vasos mediastínicos sin alteraciones. No se observan linfonodos mediastínicos aumentados de tamaño. Engrosamiento de la pleura parietal y visceral, mayor hacia las bases, con realce tras la administración del medio de contraste, con compromiso de la pleura mediastínica. Hacia posterior se observan algunos nódulos, hipodensos, de hasta 23mm. Lo anterior se asocia a moderado a severo derrame pleural loculado. Árbol traqueo-bronquial principal permeable. Nódulos espiculados con calcificaciones en lóbulo superior derecho, de hasta 15mm. Severo enfisema panlobulillar bilateral mayor hacia ápices. Bula apical derecha de 28mm. Atelectasia de lóbulo medio e inferior derecho. Esqueleto torácico sin lesiones traumáticas ni infiltrativas evidentes. Bocio difuso multinodular, con nódulos sólido-quisticos asociado a calcificaciones.
Impresión: Examen sin evidencias de tromboembolismo pulmonar. Moderado a severo derrame pleural derecho loculado. Leve derrame pericárdico. Enfisema panlobulillar. Bocio tiroideo de aspecto nodular complementar con US para caracterizar.